TC DE TÓRAX

DESCRIPCIÓN DE HALLAZGOS:
Tráquea y bronquios de calibre normal, permeables. Escasas imágenes de impactación mucosa en lóbulo medio. No se identifican áreas de condensación ni nódulos pulmonares sospechosos. Granuloma calcificado de 2 mm en segmento basal lateral del lóbulo inferior izquierdo. Superficies pleurales y pericardio sin alteraciones. Grandes vasos mediastínicos de calibre y trayecto conservados. Placa calcificada en arco de la aorta. Corazón de tamaño normal. No se identifican adenopatías mediastínicas ni axilares. No se identifican lesiones óseas de carácter destructivo. Osteopenia difusa leve. Cambios degenerativos de la columna dorsal. Secuelas de fractura en arcos anteriores del tercer, cuarto, quinto y sexto arco costal a izquierda. Cambios postquirúrgicos de mastectomía derecha.

IMPRESIÓN:
Examen sin evidencias de compromiso metastásico al tórax. Ateromatosis aórtica.